TC DE TÓRAX
HALLAZGOS: Árbol traqueo bronquial principal permeable. Pulmones sin imágenes de condensación. Nódulo calcificado de 5 mm en el segmento basal posterior del lóbulo inferior derecho, benigno. No se observa otros nódulos pulmonares. No se observa derrame pleural. Cisura accesoria en el lóbulo superior izquierdo, como variante anatómica. Pericardio sin alteraciones. Corazón de tamaño normal. Calcificaciones en arterias coronarias. Grandes vasos mediastínicos son de trayecto normal. Tronco de arteria pulmonar mide 21 mm de diámetro. Linfonodos mediastínicos son de tamaño normal. No se evidencian lesiones traumáticas ni destructivas en esqueleto torácico. Espondilosis dorsal.
IMPRESIÓN: Examen sin evidencias de diseminación torácica.